TC DE TÓRAX

HALLAZGOS:
Árbol traqueo-bronquial principal permeable. Pulmones sin imágenes de condensación. Nódulo de 4 mm en segmento superior del LII (imagen 63). Superficies pleurales y pericardio sin alteraciones. Corazón de tamaño normal. Grandes vasos mediastínicos de trayecto y calibre normales. No se observan linfonodos mediastínicos aumentados de tamaño. Leve aumento de tamaño de la glándula tiroides. Pequeña hernia hiatal por deslizamiento. Cambios degenerativos del esqueleto torácico, sin lesiones infiltrativas evidentes.

IMPRESIÓN:
Pequeño nódulo pulmonar izquierdo de naturaleza indeterminada. Pequeña hernia hiatal.